Tomografía computada de tórax

Hallazgos:
Vía aérea principal permeable. No se observan focos de condensación ni nódulos mayores de 5 mm. No se observan signos enfermedad pulmonar intersticial. Pleura normal. Corazón de tamaño normal. Pequeñas calcificaciones de la arteria coronaria derecha. Leve derrame pericárdico. Grandes vasos mediastínicos de calibre normal. Placas de ateroma calcificadas del arco aórtico y de la aorta descendente. Placa calcificada de la pared de la arteria carótida común izquierda. No se observan linfonodos mediastínicos aumentados de tamaño. Esqueleto torácico sin lesiones traumáticas ni destructivas.

Impresión diagnóstica:
No se observan hallazgos sugerentes de enfermedad pulmonar difusa. Leve derrame pericárdico. Ateromatosis aórtica y coronaria.